TC de tórax

Hallazgos:
Árbol traqueobronquial permeable, de calibre conservado. Grandes vasos mediastínicos sin alteraciones salvo algunas placas ateromatosas en las paredes aorticas. En la región mediastínica no se observa cambios significativos en las imágenes de adenopatias confluentes. Aumento del engrosamiento septal lobulillar y centrolobulillar en lobulo superior izquierdo, en comparación con examen de diciembre del 2009. La opacidad pulmonar mal delimitada visible en ángulo costofrénico izquierdo, se observa discretamente mayor, pero tampoco constituye una lesion mensurable. Los nódulos pulmonares anteriormente descritos persisten de similares características y sin aumento significativo en sus tamaños. El corazón presenta leve cantidad de derrame pericárdico de similar cuantía que examen previo. No observo signos de derrame pleural ni neumotórax.

Impresión diagnóstica:
Leve aumento del compromiso intersticial de aspecto linfangítico con respecto a examen previo. Pequeños nódulos pulmonares de naturaleza indeterminada sin cambios.